TOMOGRAFÍA COMPUTADA DE TÓRAX

HALLAZGOS:
Vía aérea principal permeable. No se observa focos de condensación. El nódulo sólido lobulado del segmento superior del lóbulo inferior izquierdo ha aumentado de 8 a 9 mm, respecto a examen de Octubre de 2015. El mismo nódulo medía 4 mm en el examen de Diciembre de 2014. No han aparecido nuevos nódulos. Superficies pleurales y pericardio sin alteraciones. Corazón de tamaño normal. Grandes vasos mediastínicos de trayecto y calibre normales. No se observa linfonodos hiliares ni mediastínicos aumentados de tamaño. Esqueleto torácico sin lesiones traumáticas ni infiltrativas evidentes. Reservorio subcutáneo pectoral derecho con catéter con extremo distal en aurícula derecha.

IMPRESIÓN:
Nódulo pulmonar izquierdo de mayor tamaño que en exámenes previos, con aspecto de una lesión neoplásica.